TOMOGRAFÍA COMPUTADA DE TÓRAX

HALLAZGOS:
Tráquea y bronquios principales permeables. Nódulos pulmonares: Pulmón derecho: - Segmento apical (2 y 4 mm). - Segmento anterior, dos nódulos de 2 y 7 mm. - En el segmento posterior persiste oclusión del bronquio segmentario correspondiente y una masa mal delimitada que mide aproximadamente 2,4 cm de diámetro v/s 2,2 cm en el estudio previo. - Lóbulo medio persisten dos nódulos en el segmento medial de 4 y 7 mm, el primero de ellos calcificado, sin variación. Lóbulo inferior: - Hacia el segmento superior 1 nódulo subpleural de 7 mm. - Segmento basal lateral, un nódulo de 10 mm, subpleural. - Segmento basal posterior y medial, se han hecho evidentes nódulos de 6 y 7 mm, que en estudio previo correspondían a opacidades de menos de 3 mm cada uno. Pulmón izquierdo: Lóbulo inferior: - Segmento superior persiste nódulo de 3 mm. - Segmento basal lateral el nódulo que en examen actual mide 6 mm y en el estudio previo medía 5 mm, hay otro nódulo de 4 mm, que no ha variado. - Segmento basal posterior tras nódulo de 5 mm, dos de ellos adyacentes entre sí y otro de 3 mm, sin variaciones. Respecto a estudio previo, la mayoría de estos nódulos permanece de similar tamaño, salvo aquellos descritos en el segmento basal medial del lóbulo inferior derecho que han aumentado de tamaño. Adenopatía mediastínica subcarinal de 16 mm en el estudio previo correspondía a un linfonodo de 10 mm.

IMPRESIÓN:
Adenopatía mediastínica de mayor tamaño que en estudio previo. Dos nódulos pulmonares en lóbulo inferior derecho que también han experimentado aumento de tamaño, el resto permanece estable.